TC DE TÓRAX

HALLAZGOS:
Árbol tráqueo-bronquial principal permeable. Grandes vasos mediastínicos de trayecto y calibre normal. Ateromatosis cálcica áortica y de las arterias coronarias. Como variante la arteria coronaria derecha nace del seno coronario izquierdo Pulmones bien insuflados, sin imágenes de condensación. Nódulo subsólido de 6mm en segmento basal lateral del LID. No se observa derrame pleural. No se observa linfonodos mediastínicos aumentados de tamaño. Corazón de tamaño normal. Fusión por puente oseo de los arcos costales posteriores 3 y 4 a izquierda.

IMPRESIÓN:
Nódulo pulmonar subsolido, se sugiere controlar con TC en 3 meses para descartar origen inflamatorio. Ateromatosis cálcica aórtica.